INFORME DE TC DE TÓRAX

DESCRIPCIÓN DE HALLAZGOS:
Árbol traqueo-bronquial principal permeable. Pulmones sin imágenes de condensación. Opacidades reticulares y en vidrio esmerilado bilaterales, simétricas, subpleurales en los lóbulos inferiores y segmento lateral del lóbulo medio. Nódulos pulmonares sólidos subpleurales de hasta 9 mm en el LSD (imagen 106), LM (imagen 172), LID (imagen 136), y en el LII (imágenes 172 y 188). Leve enfisema centrolobulillar y paraseptal bilateral apical. Superficies pleurales y pericardio sin alteraciones, este último se ubica a 10 mm del esternón. Corazón de tamaño normal. Calcificación del anillo de la válvula mitral. Imágenes hiperdensas en un "molde" de aproximadamente 31 mm en el lumen de la aurícula derecha. Extensa ateromatosis cálcica de las arterias coronarias, predominantemente de la arteria coronaria izquierda y su rama descendiente anterior. Placas ateromatosas calcificadas que no determinan estenosis significativa aórticas y de los vasos supraaorticos. Las calcificaciones aórticas comprometen la raíz y la primera porción de la aorta ascendente. Calcificaciones lineales intraluminales en la vena cava superior e inferior. La vena yugular interna derecha es muy pequeña. No se observa linfonodos mediastínicos aumentados de tamaño. Esqueleto torácico sin lesiones traumáticas ni infiltrativas evidentes. Disminución difusa de la densidad hepática.

IMPRESIÓN DIAGNÓSTICA:
Extensa ateromatosis coronaria. Ateromatosis cálcica aortica y de vasos supraaorticos. Calcificaciones intraluminales en venas cavas superior e inferior y menor calibre de vena yugular interna derecha, sugerentes de trombosis crónica. Posible trombo calcificado intraluminal en aurícula derecha. Nódulos pulmonares bilaterales de naturaleza indeterminada. Leve enfisema pulmonar. Vidrio esmerilado subpleural bilateral que puede corresponder a enfermedad pulmonar intersticial . Esteatosis hepática difusa.